Informe de TC de tórax
Hallazgos: Vía aérea principal permeable. Intubación monobronquial derecha. Atelectasias bibasales. No se observa nódulos pulmonares sospechosos. No se identifica derrame pleural. Grandes vasos mediastínicos permeables y de calibre conservado. Corazón de tamaño normal. No se observa derrame pericárdico. Linfonodos mediastínicos de tamaño normal. Leve neumomediastino y leve enfisema de partes blandas cervical inferior. Sonda enteral avanzada a estómago. Esqueleto torácico sin lesiones infiltrativas. Moderada cantidad de gas retroperitoneal en relación al hilio renal izquierdo.
Impresión diagnóstica: Neumomediastino y enfisema cervical leves. Atelectasias bibasales. Retroneumoperitoneo.